Informe de TC de tórax
Hallazgos: Vía aérea principal permeable. Escaso enfisema centrolobulillar bilateral. No se observa focos de condensación ni nódulos pulmonares sospechosos. Superficies pleurales sin alteraciones. No se identifica derrame pleural. Corazón de tamaño normal. Pericardio sin alteraciones. Calcificaciones coronarias. Grandes vasos mediastínicos de calibre normal. Aorta levemente elongada. Placas de ateroma calcificadas en el arco aórtico y origen de la subclavia izquierda. No se aprecia linfonodos mediastínicos aumentados de tamaño. Esqueleto torácico sin lesiones infiltrativas.
Impresión: Sin evidencia de derrame pleural. Leve enfisema pulmonar. Ateromatosis calcificada aortocoronaria y de troncos supraaórticos.